TC de tórax
Hallazgos: Vía aérea principal permeable. No se observan focos de condensación. Algunos nódulos pulmonares bilaterales menores de 4 mm. Imagen quística de 37 mm en el segmento basal medial del lóbulo inferior derecho. No se observa derrame pleural ni neumotórax. Aorta torácica permeable y de calibre conservado, con algunas placas de ateroma calcificadas parietales. Tronco de la arteria pulmonar de calibre normal. Defectos de llene en ramas arteriales pulmonares para el segmento apical del lóbulo superior derecho y para los segmentos basales del lóbulo inferior izquierdo compatibles con trombos, con extensión a ramas subsegmentarias. Cámaras cardíacas de tamaño conservado. Calcificaciones en arterias coronarias. Linfonodos mediastínicos de tamaño normal. Pequeña hernia hiatal por deslizamiento. Pequeño nódulo hipodenso en el lóbulo tiroideo izquierdo de 4 mm.
Impresión: Tromboembolismo pulmonar segmentario bilateral sin signos de sobrecarga ventricular. Pequeños nódulos pulmonares bialterales de naturaleza indeterminada. Ateromatosis cálcica aórtica y de arterias coronarias.